TC de tórax

Descripción de hallazgos:
Vía aérea principal permeable. Engrosamiento bilateral de las paredes bronquiales. Persisten los focos de condensación en segmento anterior del lóbulo superior derecho, lateral del lóbulo medio y gran parte del lóbulo inferior derecho, persistiendo el patrón heterogéneo con zonas hiperlúcidas centrales, sin variaciones significativas de la extensión del compromiso. Nódulo sólido de 10 mm en el segmento apical del lóbulo superior derecho y nódulos de 3 mm en el segmento superior del lóbulo inferior izquierdo, sin cambios. Atelectasias subsegmentarias basales izquierdas. Enfisema pulmonar leve. Moderado derrame pleural derecho. No se observa derrame pleural a izquierda. Grandes vasos mediastínicos de trayecto conservado. El tronco de la arteria pulmonar mide 34 mm. Corazón aumentado de tamaño. Calcificaciones en arterias coronarias. Leve derrame pericárdico. Linfonodos mediastínicos de hasta 10 mm.

Impresión:
Focos de condensación derechos estables en extensión. El patrón heterogéneo con areas hiperlucidas centrales sugiere fenómenos embólicos asociados. Nódulos pulmonares bilaterales de naturaleza indeterminada. Moderado derrame pleural derecho.